HALLAZGOS:
Traquea y bronquios principales permeables. Campos pulmonares bien expandidos . Leve derrame pleural bilateral. atelectasias bibasales. arteria pulmonar en tronco y ramas adecuadamente contrastadas permeable y de calibre normal. Corazón de tamaño aumentado. No hay derrame pericardio . Grandes vasos del tórax sin alteraciones.

IMPRESIÓN:
Cardiomegalia global. Leve derrame pleural bilateral. atelectasias bibasales.